TC de tórax

Hallazgos:
Masa de 3.3 cm. de diámetro, comprometiendo parte del segmento superior del lóbulo inferior y segmento basal posterior de este lóbulo. Su contorno es espiculado y contacta con la superficie pleural. En este lobulo se observa dos nódulos satélites , el mayor de ellos de 6 mm. En el lobulo medio se observa un nodulo de 3,7 mm. En el pulmon izquierdo se identifica tres nódulos, el mayor de 6 mm de diámetro Tres nódulos en el pulmón derecho y 3 en el izquierdo, el mayor de ellos de aproximadamente 7,6 mm., ubicado en el segmento ápico posterior del lóbulo superior izquierdo. En el segmento anterior del lóbulo superior izquierdo se observa además una opacidad focal redondeada de aproximadamente 2 cm. de diámetro en el eje mayor rodeando estructuras bronquiales subsegmentarias. Provoca retracción de la pleura mediastínica adyacente.

Impresión:
Masa pulmonar del lóbulo inferior derecho de aspecto neoplásico. Nódulos pulmonares bilaterales posiblemente metastáticos. Lesión focal en el segmento anterior del lóbulo superior izquierdo también posiblemente neoplásica.